Hallazgos: Tráquea y bronquios principales permeables. Traqueocele lateral derecho a nivel del opérculo torácico, sin significado patológico. Pulmones adecuadamente insuflados, sin imágenes de condensación, ni nódulos. Superficies pleurales normales, no se demostró derrame pleural, ni pericárdico. Corazón y estructuras vasculares mediastínicas de calibre y trayecto normales. No hay adenopatías en mediastino.
Impresión: Sin hallazgos de significado patológico.